INFORME DE TC DE TÓRAX

ANTECEDENTES CLÍNICOS:
Cáncer de recto superior estudio de etapificación.

HALLAZGOS:
Artefacto de movimiento lo que degrada la calidad de imagen. Vía aérea principal permeable. No se observan focos de condensación. Se visualizan pequeños nódulos pulmonares sólidos uno de 3 mm en segmento basal posterior del lóbulo inferior izquierdo (imagen 197), dos de 2 mm cada uno en el segmento basal lateral del lóbulo inferior derecho (imagen 171 y166), de 4 mm en segmento lateral del lóbulo medio (imagen 155), uno de 4 mm en el segmento medial del lóbulo medio (imagen 129), de 3 mm en el segmento inferior de la língula (imagen 129) y uno de 4 mm en el segmento anterior del lóbulo superior izquierdo (imagen 83). Atelectasias lineales en la lingula. Pleura y pericardio sin alteraciones. Corazón de tamaño normales. Grandes vasos mediastínicos de trayecto calibre normales, permeables. Ateromatosis calcificada aorto-coronario. No se observan linfonodos mediastínicos aumentados de tamaño. Espondilosis dorsal. No se observan lesiones óseas traumáticas ni destructivas en el esqueleto torácico. Nódulo tiroideo izquierdo de 4mm.

IMPRESIÓN:
Pequeños nódulos sólidos pulmonares bilaterales, inespecíficos. Nódulo tiroideo izquierdo. Ateromatosis aorto-coronaria.